TC de tórax
Descripción de hallazgos: Tráquea y bronquios principales permeables. La extensa lesión de aspecto neoplásico del pulmón derecho que ocupa el lóbulo inferior e hiliar ha disminuido de tamaño, siendo particularmente menor su compromiso y extensión hacia la región hiliar.. También han disminuido las opacidades en vidrio esmerilado adyacentes y en relación al LSD. Disminución del engrosamiento y estenosis de los principales bronquios y estructuras vasculares comprometidas. Por ejemplo, en este control los bronquios para el lóbulo superior, medio e inferior derechos se observan permeables, persistiendo la obliteración más distal a nivel de ambos segmentos del lóbulo medio y de algunos de los segmentos basales del LID. Respeto a la estenosis de los vasos hiliares, persiste el compromiso del lóbulo medio. También ha disminuido de forma significativa el engrosamiento de septos, particularmente en el lóbulo medio e inferior derecho, así como el tamaño y densidad de los pequeños nódulos asociados. Los numerosos nódulos pulmonares bilaterales que eran de hasta 4 mm, en su mayoría muestran disminución de densidad y algunos incluso de su tamaño. Ya no se observa derrame pleural. Aorta torácica de calibre conservado, con pequeñas calcificaciones parietales en el arco. Arteria pulmonar de calibre normal, mide 26 mm. Corazón de tamaño normal. Sin derrame pericàrdico. Aorta de trayecto y calibre conservado. El tejido con densidad de partes blandas de aspecto neoplásico o adenopatías, que marginan parte del bronquio fuente e hilio derechos, muestran leve disminución de espesor. Lesiones escleróticas en cuerpos vertebrales y esternón de aspecto secundario, se observan similar tamaño y con aumento de su densidad. No han apareciendo nuevas lesiones evidentes en esqueleto torácico.
Impresión diagnóstica: Extensa lesión neoplásica pulmonar derecha, que ha disminuido de tamaño y muestra menor compromiso de las estructuras broncovasculares respecto al estudio previo. Se ha resuelto el derrame pleural derecho. Disminución del engrosamiento intersticial nodular del pulmonar derecho (linfangitis carcinomatosa). Han disminuido en tamaño y densidad la mayoría de los nódulos pulmonares bilaterales. Lesiones óseas escleróticas de aspecto metastásico, estables en número, sólo observando aumento de su densidad respecto a control previo.